Hallazgos:
Vía aérea central permeable. Parénquima pulmonar de volumen y arquitectura normal, escasas imágenes de impactación mucosa bronquiolar. No observo signos de enfermedad pulmonar intersticial. Corazón y vasos del mediastino de calibre y trayecto conservado, no hay adenopatías mediastínicas. Superficies pleurales normales. Pericardio fino y sin derrame.

Impresión:
Sin hallazgos de significado patológico .